TOMOGRAFÍA COMPUTADA DE TÓRAX

HALLAZGOS:
Artefacto por movimiento respiratorio hacia las bases pulmonares. Árbol traqueo-bronquial principal permeable. No se observa focos de condensación. Tampoco hay nódulos pulmonares de aspecto sospechoso. No se observan engrosamiento ni derrame pleural. Tampoco hay neumotórax. Corazón de tamaño normal. No se observa engrosamiento ni derrame pericárdico. Válvula mitral protésica. Ateromatosis coronaria, con signos de revascularización miocárdica, Grandes vasos mediastínicos de trayecto y calibre conservados. Como variante anatómica, se identifica nacimiento de la arteria vertebral izquierda a partir del arco aórtico. Ateromatosis calcificada aórtica. No se observa adenopatías hiliares ni mediastínicas. Suturas metálicas de esternotomía continuos. No se observa lesiones óseas destructivas.

IMPRESIÓN DIAGNÓSTICA:
Ateromatosis calcificada aortocoronaria, con signos de revascularización miocárdica.